HALLAZGOS: Aorta de trayecto y calibre conservados, con diámetros dentro de límites normales. Vasos arteriales supraaórticos principales permeables, de trayecto y calibre conservados. Se logra un adecuado contraste de la arteria pulmonar, que a nivel de la bifurcación tiene calibre normal. Presenta múltiples defectos de llene de aspecto tromboembólico en ramas para el lóbulo medio, ramas interlobares con mayor compromiso a izquierda, derecha y ramas de algunos segmentos basales de ambos lóbulos inferiores. Los principales vasos mediastínicos presentan una disposición normal. Cámaras cardiacas de tamaño normal, sin desviación de septo y con relación VD/VI menor a 1. Árbol tráqueo-bronquial principal permeable. Condensación con base pleural y focos de densidades en vidrio esmerilado en los segmentos basales posterior y anteromedial del lóbulo inferior izquierdo. No se observa derrame pleural. No se observa linfonodos mediastínicos aumentados de tamaño.
IMPRESIÓN: Tromboembolismo pulmonar bilateral con signos de infarto en el lóbulo inferior izquierdo, sin evidencia de sobrecarga ventricular derecha.